Hallazgos: Examen técnicamente adecuado, con buena opacificación de la arteria pulmonar y sus ramas. No se observan defectos de llene en el árbol arterial pulmonar compatibles con trombos. Tronco de la arteria pulmonar de 32 mm de diámetro. Cámaras cardiacas de tamaño conservado, con relación VD/VI < 1. Ateromatosis coronaria. Grandes vasos mediastínicos de calibre normal. Ateromatosis aórtica. No se observan linfonodos mediastínicos aumentados de tamaño. Moderado derrame pericárdico. Leve a moderado derrame pleural bilateral. Árbol traqueo-bronquial principal permeable. Pulmones adecuadamente insuflados, sin nódulos sospechosos. Quiste pulmonar con contenido aéreo de 23 mm en el segmento anterior del lóbulo superior izquierdo. Atelectasias subsegmentarias bibasales mayores a izquierda, y atelectasia total de la língula. Esqueleto torácico sin lesiones traumáticas ni infiltrativas evidentes. Nódulo tiroideo derecho de 20 mm. Edema del tejido subcutáneo torácico.
Impresión: Examen sin evidencias de tromboembolismo pulmonar. Dilatación del tronco de la arteria pulmonar. Quiste pulmonar adherido a izquierda. Atelectasia total de la língula y subsegmentarias bibasales. Leve a moderado derrame pleural bilateral. Moderado derrame pericárdico. Ateromatosis aortocoronaria. Nódulo tiroideo derecho.